Informe de TC de tórax
Hallazgos: Vía aérea principal permeable. Traqueostomía bien situada. Pequeñas formaciones quisticas subpleurales en el segmento lingular inferior y una de mayor tamaño, de paredes engrosadas y con contenido líquido, que se extiende hacia craneal y aparentemente se comunica con la cavidad pleural. En la base derecha entre el lóbulo medio e inferior se observa una imagen de similares características, difícil de precisar si corresponde a un quiste pulmonar subpleural con contenido liquido o a colección pleural intracisural. Opacidades de relleno alveolar en los lóbulos superiores sin variaciones significativas. Se han agregado algunos focos de relleno alveolar y densidades nodulares centrolobulillares en los segmentos superiores de los lóbulos inferiores. Atelectasias subsegmentaria de los lóbulos inferiores. Los dos tubos pleurales izquierdos con extremos orientados hacia el tercio superior del hemitórax. Vasos mediastínicos sin variaciones. Linfonodos mediastínicos de tamaño normal. Corazón de tamaño normal. Leve derrame pericárdico. Moderado enfisema de las partes blandas de la pared toracoabdominal y cervical bilateral mayor a izquierda, de similar cuantía que en examen previo. Leve neumomediastino. Catéter venoso izquierdo con extremo en vena cava superior. Sonda enteral con extremo infradiafragmático.
Impresión: Colecciones líquido-aéreas pulmonares-pleurales estables en tamaño. Hidroneumotórax izquierdo de leve menor cuantía que en examen previo. Focos de relleno alveolar pulmonares bilaterales. Leve derrame pericárdico. Moderado enfisema de las partes blandas cervical y de pared toracoabdominal y leve neumomediastino.